INFORME DE TC DE TÓRAX
HALLAZGOS: Vía aérea principal permeable. Divertículo traqueal posterolateral derecho. Algunas bronquiectasias cilíndricas en los lóbulos superiores. No se observa focos de condensación. Nódulos centrolobulillares algunos con distribución en "árbol en brote" en el segmento posterior del lóbulo superior derecho, de menor cuantía que en estudio previo. No se observa nódulos de carácter sospechoso ni derrame pleural. Grandes vasos mediastínicos permeables y de calibre conservado, con placas de ateroma parcialmente calcificadas aórticas. No hay representación de la vena yugular interna derecha, posiblemente por secuelas de trombosis. Corazón de tamaño normal. No se observa derrame pericárdico. No se observa linfonodos aumentados de tamaño. Reservorio de quimioterapia subcutáneo pectoral derecho, con extremo de catéter en vena cava superior. No se observa lesiones óseas destructivas.
IMPRESIÓN DIAGNÓSTICA: Sin evidencias de diseminación secundaria. Signos de bronquiolitis infecciosa del lóbulo superior derecho, menor que en estudio previo. Ateromatosis aórtica. Bronquiectasias en lóbulos superiores.